Informe de TC de tórax

Hallazgos:
Tubo endotraqueal en posición adecuada. No se observan signos de lesión de la vía aérea. Tráquea y bronquios principales permeables. Derrame pleural bilateral de leve cuantía. Neumotórax laminar a derecha. Drenaje pleural derecho anterior con su extremo distal en tercio medio. Foco de condensación con broncograma aéreo en el lóbulo inferior derecho, con diminución de volumen de este. Bandas atelectásicas en el lóbulo inferior izquierdo. Estructuras vasculares mediastínicas de trayecto y calibre normales. Línea venosa en vena cava superior Escasas placas calcificadas en el arco aórtico. Corazón de tamaño normal. Pericardio fino. Calcificaciones en territorio de arterias coronarias. Escasas trazas de gas en mediastino anterior. Fractura en el arco anterior de la sexta, séptima y octava costilla derecha con callo óseo.

Impresión diagnóstica:
Sin evidencia de lesión de la vía aérea.